Tomografía computada de tórax

Hallazgos:
Extenso derrame pleural izquierdo, con densidad de líquido. Gran masa mediastínica prevascular y visceral de predominio izquierdo, con extensión a la región cervical inferior, a izquierda rodeando los vasos del cuello y la vena innominada, presenta algunas áreas hipodensas de aspecto quístico y otras sólidas nodulares, desplaza completamente hacia el lado derecho las estructuras del mediastino, envuelve los grandes vasos mediastínicos y contacta el pericardio de las cavidades izquierdas y la pared torácica. Además, infiltra las estructuras broncovasculares del hilio pulmonar izquierdo y se extiende bajo la carina. Tráquea permeable. Atelectasia completa del pulmón izquierdo, con colapso del bronquio para el lóbulo superior. No se observa derrame pleural a derecha. Adenopatías cervicales inferiores bilaterales de hasta 18 mm y paracardíacas, a izquierda de 12 mm. Vena cava superior permeable, signos de edema y congestión venosa de la pared torácica, especialmente a izquierda. Corazón de tamaño normal, no se observa derrame pericárdico. Sin lesiones óseas de carácter destructivo.

Impresión:
Gran masa sólido-quística mediastínica, de aspecto neoplásico, según lo descrito. Derrame pleural izquierdo extenso y atelectasia completa del pulmón izquierdo. Adenopatías cervicales inferiores y mediastínicas.